Tomografía computada de tórax
Descripción de hallazgos: Árbol tráqueo-bronquial principal permeable. Grandes vasos mediastínicos de trayecto y calibre normal. No se observan nódulos sospechosos. No se observan adenopatías mediastínicas. No se observa derrame pleural. Corazón de tamaño normal. No se observan lesiones óseas toráxicos destructivas.
Impresión diagnóstica: Examen sin hallazgos patológicos.